TC de tórax
Hallazgos: Examen técnicamente adecuado, con buena opacificación de la arteria pulmonar y sus ramas. Se observa un trombo de morfología aguda a nivel de la arteria lobar del lóbulo medio y segmentos basales posteriores del LID, de igual extensión que el examen previo. No se identifican nuevos defectos de llene de arteria pulmonar y sus ramas segmentarias. Tronco de la arteria pulmonar de 27 mm de diámetro. Cámaras cardiacas de tamaño conservado, con relación VD/VI < 1. Grandes vasos mediastínicos sin alteraciones. No se observan linfonodos mediastínicos aumentados de tamaño. Superficies pleurales y pericardio sin alteraciones. Árbol traqueo-bronquial principal permeable. Persisten las opacidades de morfología lobulada del segmento basal posterior del LID, asociadas a vidrio esmerilado periférico que impresiona corresponder bronquiectasia varicosa asociada a impactación mucosa. Escasas atelectasias subsegmentarias periféricas de los segmentos apicales. Esqueleto torácico sin lesiones. Reservorio de quimioterapia en tejido subcutáneo sobre el músculo pectoral izquierdo y catéter venoso con extremo distal en vena cava superior.
Impresión: Tromboembolismo pulmonar de la rama lobar para el LM y segmentos basales posteriores del LID, sin cambios significativos con respecto al examen anterior. Bronquiectasia varicosa del segmento basal posterior del LID con impactación mucosa, sin cambios.